Informe de TC de tórax
Hallazgos: Árbol tráqueo bronquial principal permeable. Pequeño traqueocele postero-lateral derecho. Tenues nódulos centrolobulillares en vidrio esmerilado bilaterales, principalmente en los lóbulos superiores, mayor a izquierda. Destaca una opacidad nodular subsólida redondeada con broncograma aéreo en el periferia del segmento superior del lóbulo inferior derecho, de aproximadamente 29 mm. Superficies pleurales y pericardio sin alteraciones. Corazón de tamaño normal. No se identifica linfonodos mediastínicos mayores a 10 mm. Esqueleto torácico sin lesiones infiltrativas.
Impresión diagnóstica: Compromiso pulmonar nodular centrolobulillar bilateral, que puede ser de origen inflamatorio. Nódulo subsólido del lóbulo inferior derecho de naturaleza indeterminada. Entre los diagnósticos diferenciales considerar foco de neumonía organizada versus neoplasia. Indispensable controlar.